Tomografía computada de tórax
Hallazgos: Árbol tráqueo-bronquial principal permeable. Pulmones bien insuflados, sin sombras de condensación ni nódulos. No se observa derrame pleural ni neumotórax. No se observa linfonodos mediastínicos aumentados de tamaño. Grandes vasos mediastínicos de trayecto y calibre normal. Aorta con plazas de ateroma calcificadas, sin signos de disección, hematoma parietal, ni ulceración de placa ateromatosa. Corazón de tamaño normal, con adecuada relación entre sus cámaras. En forma incidental se evidencia irregularidad parietal de arteria renal derecha, de aspecto arrosariado.
Impresión: Examen sin evidencias de disección aórtica. Enfermedad ateromatosa calcica no estenotica de aorta toracica. Signos de displasia fibromuscular en arteria renal derecha.